TC de tórax

Descripción de hallazgos:
Vía aérea principal permeable. No se observan imágenes de condensación ni nódulos sospechosos mayores de 4 mm. Los nódulos descritos de hasta 3 mm en el examen previo no presentan cambios. Leve enfisema paraseptal. Superficies pleurales y pericardio sin alteraciones. Corazón de tamaño normal. Aorta y arteria pulmonar de trayecto y calibre normales. No se observan linfonodos mediastínicos aumentados de tamaño. Lesión esclerótica de la cabeza de la clavícula derecha, de similar tamaño que en estudio previo.

Impresión:
Imagen esclerótica de la clavícula derecha, sugerente de implante. Escaso enfisema pulmonar.